TOMOGRAFÍA COMPUTADA DE TÓRAX

HALLAZGOS:
Drenaje pleural derecho con su extremo distal en el vértice. Neumotórax marginal apical derecho. En el vértice de este pulmón se observa algunos pequeños quistes subpleurales. Banda atelectásica en el segmento medial del lóbulo medio . Derrame pleural derecho de escasa cuantía. Pulmón izquierdo sin alteraciones. El árbol tráqueo bronquial principal se observa permeable. Cámaras cardíacas de tamaño normal. No se observa linfonodos mediastínicos aumentados de tamaño.